TC de tórax

Descripción de hallazgos:
Tráquea y bronquios principales permeables, sin lesiones. Pulmones hipoinsuflados, con algunas áreas con atenuación en mosaico. Atelectasias extensas subsegmentarias en ambos lóbulos inferiores. No se observa derrame pleural ni pericárdico. Arteria carótida común izquierda nace de tronco arterial braquiocefálico. Placas ateromatosas cálcicas extrínsecas en nacimiento de la arteria subclavia izquierda. Aorta elongada, con Ateromatosis. Como variante anatómica, se observa vena cava superior izquierda persistente, la que drena al seno coronario. Arteria pulmonar aumentada de calibre, mide 41 mm. Corazón aumentado de tamaño normal. Ateromatosis coronaria derecha e izquierda. Calcificaciones severas de la válvula aórtica. Leves calcificaciones del anillo mitral. Enfisema subcutáneo cervical. En el mediastino superior, se observa aumento de la atenuación del plano graso, mal definida, asociado a burbujas de gas y algunos clips quirúrgicos, como cambios postquirúrgicos. Drenaje tubular con extremo distal en región cervical izquierda. No se identifica linfonodos mediastínicos mayores de 10 mm. Aumento difuso de la densidad ósea asociado a lesiones osteolíticas de los cuerpos vertebrales de segmentos cervicales a lumbares, como también en la cabeza humeral izquierda. A nivel de T5 se aprecia una fractura con acuñamiento anterior que condiciona acentuada hipercifosis de aproximadamente 90º, de los segmentos craneales a esta. También hay una fractura de la superficie anterior inferior de T4. En los cortes abdominales, se observa signos de daño renal crónico, múltiples quistes, y una lesión nodular densa, exofítica, de 10 mm en el tercio superior del riñón izquierdo.

Impresión:
Fractura por acuñamiento del cuerpo vertebral de T4 y T5, con acentuada hipercifosis. Múltiples lesiones osteolíticas de la columna cervical, dorsal, lumbar y humeral izquierda, que pueden corresponder a tumores pardos o lesiones secundarias. Signos de daño renal crónico, y un nódulo denso del riñón izquierdo, plantea diagnóstico diferencial entre quiste hemorrágico versus lesión sólida, sugiere estudio dirigido con TC Abdomen y Pelvis contrastado. Cambios postquirúrgicos cervicales y del mediastino superior, según lo descrito. Ateromatosis aorto - coronaria. Signos de hipertensión pulmonar, ateromatosis cálcica aortocoronaria. Esclerosis cálcica avanzada de la válvula aórtica.